TOMOGRAFÍA COMPUTADA DE TÓRAX

DESCRIPCIÓN DE HALLAZGOS:
Árbol traqueobronquial principal permeable, de calibre normal. Pulmones adecuadamente insuflados. No se observa focos de condensación. Nódulo de 6 mm en el segmento anterior del lóbulo superior izquierdo (imagen 135), rodeado de un tenue halo de vidrio esmerilado. Nódulo sólido alargado de 4mm en el segmento lateral del lóbulo medio (imagen 193), que provoca leve retracción pleural local, de aspecto residual. Superficies pleurales y pericárdicas sin alteraciones. No se observan linfonodos mayores de 10 mm. Grandes vasos mediastínicos de trayecto y calibre normal. Corazón de tamaño normal. Esqueleto torácico sin lesiones infiltrativas ni traumáticas. Espondilosis dorsal media.

IMPRESIÓN:
Nódulo del lóbulo superior izquierdo, de aspecto indeterminado. Se sugiere controlar.